Hallazgos:
Árbol tráqueo-bronquial principal permeable. No se identifican imágenes de condensación. Nódulo de 4 mm en el lóbulo superior izquierdo, subpleural (imagen 33). Pequeñas opacidades subpleurales derechas, benignas. Superficie pleural y pericardio sin alteraciones. Corazón de tamaño normal. Tronco de la arteria pulmonar de calibre normal. No se observan linfonodos mediastínicos aumentados de tamaño. Esqueleto óseo torácico sin lesiones traumáticas o infiltrativas evidentes.

Impresión diagnóstica:
Pequeño nódulo en el lóbulo superior izquierdo de naturaleza indeterminada.